TOMOGRAFÍA COMPUTADA DE TÓRAX

HALLAZGOS:
Árbol traqueo-bronquial principal permeable. Pulmones sin imágenes de condensación ni nódulos. Atelectasias subsegmentarias bibasales. Superficies pleurales y pericardio sin alteraciones. Aurículas levemente aumentadas de tamaño. Calcificaciones en plano valvular aórtico. Grandes vasos mediastínicos de calibre y trayecto normal. Ateromatosis cálcica de la aorta. No se observan linfonodos mediastínicos mayores a 10 mm. Linfonodo axilar izquierdo de 24 mm. Esqueleto torácico sin lesiones traumáticas ni destructivas. Cambios degenerativos en columna dorsal.

IMPRESIÓN DIAGNÓSTICA:
Ateromatosis aórtica. Adenopatía axilar izquierda, inespecífica.